Tomografía computada de tórax
Descripción de hallazgos: Árbol traqueobronquial principal permeable. Pulmones sin focos de condensación. Nódulos de 3 mm en el segmento superior y basal lateral del lóbulo inferior derecho (231, 240, serie 5) y lateral del lóbulo medio (241,serie 5); nódulo sólido de 7 mm en el segmento basal lateral del lóbulo inferior derecho (261, serie 5). Otros nodulillos subpleurales poligonales bilaterales con aspecto de linfonodos intrapulmonares. Nódulo calcificado en el lóbulo medio, benigno. Trazas de enfisema centroacinar. Superficies pleurales y pericardio sin alteraciones. Corazón de tamaño normal. Grandes vasos mediastínicos de calibre normal. No se observan linfonodos mediastínicos aumentados de tamaño. Esqueleto torácico sin lesiones de aspecto destructivo.
Impresión diagnóstica: Pequeños nódulos pulmonares derechos de naturaleza indeterminada.